HALLAZGOS:
Artefacto de movimiento e hiperinsuflación. Tráquea y bronquio lobar superior derecho permeables. Ocupación por contenido hipodenso de los bronquios fuente izquierdo e intermedio derecho con imagen de atelectasia completa del pulmón izquierdo y lobar de los lóbulos inferior derecho y medio. En particular el segmento basal posterior del lóbulo inferior derecho muestra densidad heterogénea, que puede corresponder a foco de condensación o infarto dado antecedentes. Desviación del mediastino a la izquierda e hiperinsuflación compensatoria del lóbulo superior derecho. Opacidades en vidrio esmerilado y otro pequeño foco de relleno alveolar en el LSD. Moderado derrame pleural bilateral mayor a izquierda. No se observa derrame pericárdico. Grandes vasos mediastínicos de calibre normal. El tronco de la arteria pulmonar mide 26 mm. Ateromatosis aórtica calcificada. No se identifican linfonodos mediastínicos aumentados de tamaño en este estudio no contrastado. No se observan lesiones óseas destructivas evidentes. Sonda enteral, con extremo distal infradiafragmático.

IMPRESIÓN DIAGNÓSTICA:
Obstrucción de los bronquios fuente izquierdo e intermedio posiblemente por tapones mucosos, que determinan atelectasias del pulmón izquierdo y de los lóbulos medio e inferior derecho. Moderado derrame pleural bilateral mayor a izquierda. Opacidades en vidrio esmerilado en el LSD de aspecto inflamatorio-infeccioso. Ateromatosis aórtica. Resto del estudio sin nuevos hallazgos.